INFORME DE TC DE TÓRAX

HALLAZGOS:
Árbol traqueo-bronquial principal permeable. Aumento del engrosamiento parietal a nivel de la unión gastroesofágica, con un espesor aproximado de 37 mm (img 104). Han aumentado de tamaño los nódulos del segmento lingular inferior, actualmente de 13 mm (img 95, medía 7 mm) y del segmento apical del LSD, actualmente de 17 mm (img 59, medía 4 mm) Hay aumento de tamaño de todo el resto de los nódulos pulmonares, así como también han aparecido nuevos nódulos en los segmentos anterior del LSD de 4 mm (img 69), superior del LID de 6 mm (img 63) y dos en el basal lateral del LID de 5 mm (img 100 y 103). Opacidades pulmonares reticulares periféricas bilaterales, sin cambios. Corazón de tamaño normal. No se observa derrame pericárdico. Grandes vasos mediastínicos son de trayecto y calibre normales. Calcificaciones parietales de la aorta y sus ramas coronarias. Linfonodos subaórticos y subcarinales aumentados de tamaño, el mayor de 11 mm en su eje corto. Esqueleto torácico sin lesiones destructivas.

IMPRESIÓN DIAGNÓSTICA:
Aumento de tamaño de la lesión parietal de la unión gastroesofágica, así como también de los nódulos pulmonares, con aparición de nuevos nódulos. Adenopatías mediastínicas. Ateromatosis aortocoronaria.